Tomografía computada de tórax
Hallazgos: Árbol traqueo-bronquial principal permeable. Contenido hipodenso en el bronquio para el segmento basal medial del lóbulo inferior derecho. Pulmones adecuadamente insuflados, no se observa focos de condensación ni nódulos sospechosos. Retículo intralobulillar subpleural, bilateral, más evidente en las bases, que se acompaña de algunas bronquiolectasias por tracción y vidrio esmerilado, más evidentes en los segmentos basales. No se observa panalización. Algunas áreas de mosaico basal derecho, con mínimo atrapamiento aéreo. No se identifica derrame pleural. Corazón de tamaño normal. Pericardio sin alteraciones Grandes vasos mediastínicos de trayecto y calibre normales. No se observa linfonodos mediastínicos aumentados de tamaño. Linfonodos hiliares derechos calcificados. Esqueleto torácico sin evidencia lesiones traumáticas ni destructivas. Pequeña lesión radiolúcida de 4 mm en la periferia del manubrio esternal, de aspecto no agresivo. Bocio y nódulos tiroideos hipodensos de hasta 7 mm.
Impresión diagnóstica: Enfermedad pulmonar difusa, con algunos elementos de fibrosis, con patrón de probable UIP. Bocio y nódulos tiroideos.